TC de tórax
Hallazgos: Árbol tráqueo- bronquial principal permeable. No se observan imágenes de condensación ni nódulos sospechosos. Nódulo poligonal de 4 mm en el lóbulo medio, con aspecto de linfonodo intrapulmonar. Superficies pleurales y pericardio sin alteraciones. Corazón de tamaño normal. Grandes vasos mediastínicos de calibre y trayecto conservado, con una pequeña placa ateromatosa calcificada en el arco aórtico. No se observa linfonodos mediastínicos aumentados de tamaño. No se observan lesiones óseas destructivas. Imágenes nodulares escleróticas en cuerpos vertebrales T3 y T5, compatibles con focos de enostosis.
Impresión: Examen sin hallazgos significativos.